Tomografía computada de tórax

Hallazgos:
Árbol traqueo-bronquial principal permeable. Nódulos de 3 mm en segmento superior de la língula (imagen 125) y anterior del lóbulo superior izquierdo (102). No se observa focos de condensación. Superficies pleurales y pericárdica sin alteraciones. Corazón de tamaño normal. Grandes vasos mediastínicos de trayecto y calibre conservados. Linfonodos mediastínicos de tamaño conservado. No observo lesiones óseas destructivas. Leve acuñamiento de la plataforma superior de L1. Dos nódulos hipodensos en el lóbulo tiroideo derecho.

Impresión diagnóstica:
Pequeños nódulos pulmonares izquierdos, inespecíficos. Nódulos tiroideos.